INFORME DE TC DE TÓRAX

DESCRIPCIÓN DE HALLAZGOS:
Se logra adecuada opacificación de la arteria pulmonar, la que se observa de calibre en límite superior a nivel de su tronco principal (30mm). No se identifica defectos de llene sugerentes de trombos hasta el nivel segmentario. Extenso derrame pleural bilateral, con atelectasia pasiva secundaria en ambos lóbulos inferiores. Banda atelectásica en el segmento lingular inferior y en el lóbulo medio. Árbol Traqueo-bronquial principal permeable. Las estructuras vasculares mediastínicas de configuración habitual. No se observa linfonodos mediastínicos aumentados de tamaño. Corazón de tamaño normal. Signos de hipertrofia ventricular izquierda, la pared lateral mide hasta 13 mm. Relación ventrículo derecho ventrículo izquierdo mayor a uno. No se observa derrame pericárdico. Reflujo de medio de contraste a vena cava inferior que puede estar en el contexto de insuficiencia cardiaca. Moderada ascitis

IMPRESIÓN:
Examen negativo para tromboembolismo pulmonar hasta el nivel segmentario. Moderado a severo derrame pleural bilateral, asicado a atelectasia pasivas bilaterales. Atelectasia del segmento lingular inferior y del lóbulo medio. Moderada ascitis